Tomografía computada de tórax

Hallazgos:
En los cortes tardíos se observa una trombosis de la vena axilar asociado a dilatación de ésta y aumento difuso de la densidad del tejido adiposo circundante. La vena subclavia en su extremo proximal se observa permeable. En el punto de ingreso del catéter de quimioterapia se define parcialmente el lumen de la vena subclavia pero no se identifican evidentes trombos en su interior. El tronco venoso braquiocefálico es de calibre normal y no se observa tampoco trombosis de la vena yugular. En la extremidad superior se aprecia que la vena cefálica se une a colateral y drena a través de la región inferior del tórax. Los grandes vasos y tronco supraaórtico presentan configuración y calibre normal. Calcificación de la región del ductus en la aorta. Corazón de tamaño normal. No se observan linfonodos mediastínicos aumentados de tamaño. Tráquea y bronquios principales permeables. En el parénquima no se visualizan nódulos, focos de condensación ni signos de enfermedad intersticial. Superficies pleurales normales.

Impresión:
Hallazgos compatibles con trombosis de la vena axilar derecha. Es dudosa la presencia de una trombosis venosa en la vena subclavia de este mismo lado.